Informe de TC de tórax
Descripción de hallazgos: Árbol traqueo-bronquial principal permeable. No se identifican imágenes de condensación. Persisten sin cambios significativos los múltiples nódulos subpleurales. No se observa aparición de nuevos nódulos. Superficies pleurales y pericardio sin alteraciones. Corazón de tamaño normal. Grandes vasos mediastínicos de trayecto y calibre normales. No se observan linfonodos mediastínicos aumentados de tamaño. Reservorio de quimioterapia en el tejido celular subcutáneo supraclavicular derecho, con catéter con su extremo distal en la vena cava superior. Esqueleto torácico visible sin lesiones traumáticas ni destructivas. Persisten las calcificaciones pulmonares de predominio basal (osificación dendriforme), sin variaciones. Resto del examen sin nuevos hallazgos de significado patológico para consignar.
Impresión: Nódulos pulmonares subpleurales sin variaciones. Calcificaciones pulmonares sin cambios.